TOMOGRAFÍA COMPUTADA DE TÓRAX
HALLAZGOS: Tráquea y bronquios principales permeables, moderada cantidad de secreciones ocupando parcialmente el lumen de la tráquea y ambos bronquios principales mayor a derecha. Engrosamiento y distorsión de lúmenes bronquiales, difusos. Pulmones hiperinsuflados con enfisema severo heterogéneo de distribución preferente centro-lobulillar y predominio en los lóbulos superiores especialmente el derecho con formación de grandes bulas. Pequeñas imágenes de impactación mucosa y algunas opacidades peribronquiales en el lóbulo inferior derecho, especialmente en el lóbulo inferior izquierdo, compatible con fenómenos de impactación mucosa. Aorta torácica de calibre normal, arteria pulmonar aumentada de calibre hasta 40 mm. Corazón aumentado de tamaño. Derrame pericárdico moderado. Leve derrame pleural bilateral. Las imágenes del abdomen superior muestran ascitis.
IMPRESIÓN DIAGNÓSTICA: Enfisema pulmonar severo y compromiso de la vía aérea difuso. Signos de hipertensión pulmonar. Derrame pericárdico, derrame pleural bilateral y ascitis de leve cuantía. Pequeño foco de impactación mucosa bronquial en lóbulo inferior izquierdo.